Informe de TC de tórax
Hallazgos: Se logra adecuada opacificación del tronco de la arteria pulmonar y sus ramas. No se observan defectos de llene compatibles con trombos, tampoco en las arterias que en estudios previos presentaban trombo. La arteria pulmonar se encuentra aumentada de calibre, algo mayor que en examen previo, actualmente mide 34 mm de diámetro transverso. No se observan signos de sobrecarga ventricular, con relación VD/VI menor a uno. Corazón aumentado de tamaño en forma difusa, con adelgazamiento anteroseptoapical del ventrículo izquierdo sugerente de infarto antiguo, asociado a trombo apical aplanado, adosado a la superficie miocárdica. Actualmente, no se visualiza imagen hipodensa en ápex de ventrículo derecho. No se observa derrame pericárdico. Ateromatosis coronaria. Aorta y vasos supraaorticos de trayecto y calibre conservado. Algunos linfonodos mediastínicos aumentados de tamaño, los mayores a nivel paratraqueal derecho, de hasta 11 mm. Linfonodos hiliares derechos de hasta 10 mm. Moderado derrame pleural derecho con tabique pleural y algunas áreas de densidad heterogénea. Atelectasia pasiva asociada. Vía aérea principal permeable con engrosamiento peribroncovascular predominantemente hacia el lóbulo inferior derecho. Algunas bandas atelectásicas basales derechas y opacidades parenquimatosas con retracción pleural sugerente de cicatriz de infarto previo. Han aparecido áreas de relleno alveolar con opacidades en vidrio esmerilado ubicadas en el segmento superior del lóbulo inferior derecho. Persisten algunas áreas de enfisema centrolobulillares apicales izquierdas y algunos nódulos centrolobulillares en vidrio esmerilado de predominio apicales. No se observa neumotórax. Atrofia renal izquierda.
Impresión diagnóstica: Examen sin evidencias de tromboembolismo pulmonar. Dilatación del tronco de la arteria pulmonar sugerente de hipertensión pulmonar. Cardiomegalia con infarto adelgazado anteroseptoapical del ventrículo izquierdo, asociado a trombo intracavitario plano y adosado a superficie miocárdica. Condensación del lóbulo inferior derecho sugerente de foco de neumonia. Adenopatías mediastínicas e hiliares derechas de aspecto reactivas. Ateromatosis coronaria. Leve derrame pleural derecho tabicado.